TC DE TÓRAX

DESCRIPCIÓN DE HALLAZGOS:
Vía aérea principal permeable. Pulmones bien insuflados. Patrón reticular bilateral, de predominio en ambas bases, donde se identifican bronquiectasias y bronquiolectasias por tracción, sin panalización. En el pulmón izquierdo se identifica los siguientes nódulos: - Nódulo de 4.9 mm en el segmento apico posterior. - Nódulo de 4.2 mm en el segmento anterior del lóbulo superior. - Nódulo de 3 mm en el segmento lingular superior. - Nódulo de 6.6 mm en el segmento superior del lóbulo inferior. - Nódulo de 3.6 mm en el segmento superior del lóbulo inferior. No se identifica neumotórax ni derrame pleural. Grandes vasos mediastínicos de morfología normal, con algunas placas ateromatosas calcificadas en la aorta. La arteria pulmonar es de calibre normal, mide 2.6 cm. No se identifican linfonodos mediastínicos aumentados de tamaño. Aumento de tamaño del ventrículo derecho, con relación VD/VI mayor a 1.

IMPRESIÓN DIAGNÓSTICA:
Signos de fibrosis pulmonar. Crecimiento del ventrículo derecho. Nódulos pulmonares izquierdos de naturaleza indeterminada. Ateromatosis cálcica aórtica.